Hallazgos: Examen técnicamente adecuado, con buena opacificación de la arteria pulmonar y sus ramas. No se observa defectos de llene en el árbol arterial pulmonar compatible con trombos. El tronco de la arteria pulmonar mide 21 mm de diámetro. Cámaras cardíacas de tamaño conservado, con relación VD/ VI < a 1. Grandes vasos mediastínicos sin alteraciones. No se observa linfonodos mediastínicos mayores a 10 mm. Superficies pleurales y pericardio sin alteraciones. Árbol traqueo bronquial principal permeable. Lóbulo de la vena ácigos como variante anatómica. Nódulos sólidos en los segmentos basal posterior del lóbulo inferior derecho de 4 mm (imagen 193), basal posterior del LII de 5 mm (imagen 172) y de 6 mm (imagen 205) y en el segmento basal anteromedial del LII de 4 mm (imagen 189). No se identifica imágenes de condensación. Esqueleto torácico sin lesiones traumáticas ni infiltrativas evidentes.
Impresión: Examen sin evidencias de tromboembolismo pulmonar. Nódulos pulmonares bilaterales de naturaleza indeterminada.